TOMOGRAFÍA COMPUTADA DE TÓRAX
HALLAZGOS: Aumento de tamaño de las masas mediastínicas conocidas, la descrita en situación subcarinal mide 50 x 29 mm (antes 40 x 34 mm), contacta el bronquio fuente derecho sin invadirlo, y el esófago desplazándolo a izquierda. Hacia el aspecto posterior invade el cuerpo vertebral de T5. La masa mediastínica anterior mide ahora 30 x 40 mm (antes 36mm), contacta íntimamente la vena cava superior comprimiéndola, si bien esta es permeable. Linfonodos mediastínicos prominentes, el mayor en situación paraesofágica derecha de aspecto superior del mediastino, mide 8 mm en su eje menor. Masa hiliar derecha de 33 x 15 mm, de posible origen adenopático. Corazón y grandes vasos sin cambios. Engrosamiento pleural circunferencial difuso a derecha, con múltiples nódulos en las cisuras que han aumentado en tamaño y número, el de mayor tamaño en la cisura menor mide 22 x 18 mm (antes 19mm), se asocia a engrosamiento de los septos interlobulillares. En situación paramediastínica derecha en el aspecto inferior adyacente al segmento medial del LM se identifica un bolsillo de gas en la cavidad pleural. Árbol traqueo-bronqueal principal permeable. Atelectasia parcial del LID y del LM paramediastínico asociado a algunas bronquiectasias. Múltiples nódulos pulmonares izquierdos menores a 3 mm. Además de la lesión lítica de T5, no se identifican otras lesiones óseas traumáticas ni destructivas.
IMPRESIÓN: Masas hiliar derecha y mediastínicas, de mayor tamaño, con invasión del cuerpo vertebral de T5. Extenso compromiso pleural derecho neoplásico, mayor que en estudio previo. Compresión de la vena cava superior y de la vena innominada, a evaluar clínicamente síndrome de vena cava superior.